Hallazgos: Vía aérea central permeable. Parénquima pulmonar de volumen y arquitectura conservados, sin signos de enfermedad pulmonar intersticial. Superficies pleurales, pericardio sin alteraciones. No observo adenopatías mediastínicas. Corazón y grandes vasos de calibre y trayecto conservados. En imagen de abdomen superior se aprecia un quiste renal izquierdo.
Impresión: Sin hallazgos de significado patológico específico.